Hallazgos: Vía aérea central permeable. No se observan imágenes de condensación. Nódulo en vidrio esmerilado puro de 7 mm en lóbulo superior derecho (imagen 120). Imagen quística en lóbulo inferior derecho sin cambios. (Imagen 235). Imagen quística del lóbulo inferior izquierdo, y banda atelectásica adyacente, sin cambios (imagen 265). Bullas subpleurales en lóbulo superior izquierdo, de similar tamaño. No han aparecido nuevos nódulos pulmonares. Superficies plaurales y pericardio sin alteraciones. Corazón y grandes vasos de calibre y trayecto normal. Ateromatosis parcialmente calcificada del arco aórtico. Linfonodos mediastñinicos de tamaño conservado. Esqueleto torácico sin lesiones agresivas. Espondilosis dorsal.
Impresión diagnóstica: Lesiones quísticas en lóbulos inferiores, y nódulo subsólido del lóbulo superior derecho, que no presentan variaciones significativas al comparar con estudio previo. Resto sin cambios.